INFORME DE TC DE TÓRAX
DESCRIPCIÓN DE HALLAZGOS: Vía aérea principal permeable. Grandes vasos mediastínicos de trayecto y calibre normal. No se observan focos de condensación ni nódulos pulmonares mayores a 4 mm. Engrosamiento de septos interlobulillares de aspecto liso y simétrico asociado a leve derrame pleural bibasal. No se observa linfonodos mediastínicos aumentados de tamaño. Corazón de tamaño normal. No se observa derrame pericárdico. Cateter venoso central derecho con lumen distal en vena cava superior.
IMPRESIÓN: Examen sin evidencia de nódulos pulmonares sospechosos. Signos de edema pulmonar asociado a leve derrame pleural bilateral.